Hallazgos: Pulmones hipoinsuflados y artefacto de movimiento respiratorio, los que limitan la adecuada evaluación del parénquima pulmonar. Vía aérea principal permeable. No se identifican focos categóricos de condensación. Atelectasias subsegmentarias basales izquierdas. Nódulo sólido de 4 mm (imagen 170) en el lóbulo superior derecho, de similar tamaño. No se observa derrame pleural. Corazón aumentado de tamaño, con dilatación de las cavidades izquierdas, sin derrame pericárdico. Ateromatosis coronaria y calcificaciones en el plano valvular aórtico. Dilatación de la aorta ascendente de hasta 42 mm, sin cambios. Resto de grandes vasos mediastínicos de calibre normal. Ateromatosis aórtica y de vasos supraaórticos. No se identifican linfonodos mediastínicos aumentados de tamaño. Pequeña adenopatía axilar derecha de 11 mm. Esqueleto torácico sin lesiones traumáticas ni destructivas. Signos de daño hepático crónico, esplenomegalia y shunts espleno-renales, sin variaciones.
Impresión: Examen sin signos de neumonia. Cardiomegalia con dilatación de las cavidades izquierdas, sin cambios. Leve dilatación de la aorta ascendente. Ateromatosis aortocoronaria y de vasos supraaórticos. Pequeña adenopatía axilar derecha, inespecífica. Daño hepático crónico, asociado a esplenomegalia y shunts porto-sistémicos, sin variaciones.